INFORME DE TC DE TÓRAX

HALLAZGOS:
Aorta torácica de calibre normal, sin evidencias des disección, hematoma mural ni ulcera . La aorta ascendente tiene un calibre aproximado de 3 cm, mientras la aorta descendente 2 cm. Arco aórtico de calibre normal, con origen conjunto del tronco arterial braquio cefálico y la carótida común izquierda. Arteria pulmonar de calibre normal, presentando adecuada permeabilidad de los segmentos proximales, sin evidencias de trombo embolismo, hasta donde fueron evaluables. Corazón de tamaño normal, pericardio fino sin derrame. Tráquea y bronquios principales permeables. Pulmones poco insuflados, con opacidad hipoventiltoria basal posterior bilateral sin evidencias de consolidación. No observo lesiones óseas traumáticas ni destructivas. Pequeña calcificación en arteria coronaria descendente anterior.

IMPRESIÓN:
Sin evidencia de síndrome aórtico agudo o tromboembolismo pulmonar.